INFORME DE TC DE TÓRAX
HALLAZGOS: Árbol traqueo-bronquial principal permeable. Leve dilatación bronquial cilíndrica basal bilateral sin cambios inflamatorios. No se observa imágenes de condensación ni nódulos pulmonares sospechosos. Banda atelectásica subsegmentaria lingular inferior. Superficies pleurales y pericardio sin alteraciones. Corazón de tamaño normal. Dilatación de la aorta ascendente y del tronco de la arteria pulmonar, miden 43 y 30 mm, respectivamente. Resto de vasos mediastínicos de calibre conservado. Ateromatosis del arco aórtico y aorta descendente. No se observan adenopatías mediastínicas, hiliares ni axilares. Esqueleto torácico sin lesiones óseas de aspecto agresivo. Espondilosis dorsal.
IMPRESIÓN DIAGNÓSTICA: Sin hallazgos sospechosos de enfermedad intersticial. Leve dilatación de la aorta ascendente y del tronco de arteria pulmonar. Ateromatosis aortocoronaria.